Tomografía computada de tórax
Antecedentes: CA renal izquierdo operado el año 2014. Control.
Hallazgos: Tráquea y bronquios permeables. No se observan focos de condensación. Pequeño nódulo calcificado en el lóbulo medio de aspecto benigno. Superficies pleurales sin engrosamientos o derrame. Aorta torácica y arteria pulmonar sin cambios. Corazón de tamaño normal. No se observan adenopatías hiliares o mediastínicas. Estructura ósea sin lesiones destructivas o infiltrativas.
Impresión: Pequeño nódulo pulmonar derecho sin cambios.